Informe de TC de tórax
Descripción de hallazgos: Catéter venoso central yugular derecho con extremo distal en el tercio distal de la vena cava superior. Árbol traqueo-bronquial principal permeable. Tubo orotraqueal con extremo distal a 10 mm de la carina. Enfisema paraseptal, sin variación significativa. Focos de condensación en todos los lóbulos pulmonares, los ubicados a derecha se encuentran marginados por tenue vidrio esmerilado. No se observan nódulos sospechosos mayores a 5 mm. Leve-moderado derrame pleural izquierdo, sin signos de loculación. Pericardio sin alteraciones. Corazón de tamaño normal. Grandes vasos mediastínicos de trayecto y calibre normales. Ateromatosis aorto-coronaria y de vasos supraaórticos sin cambios. No se observan linfonodos mediastínicos aumentados de tamaño. Ascenso del hemidiafragma derecho con atelectasias pasiva del parénquima pulmonar adyacente, sin cambios. Espondilosis dorsal. Secuelas de fractura en la cuarta a la séptima costilla derechas. Esteatosis hepática y leve ascitis perihepática sin cambios. Gran hernia umbilical con contenido parcial del estómago, intestino delgado, colon y tejido adiposo, sin signos de complicación. Resto del estudio sin cambios.
Impresión diagnóstica: Focos de condensación multilobar, multifocal compatible con proceso inflamatorio infeccioso en evolución. Leve-moderado derrame pleural izquierdo, sin signos de loculación. Enfisema paraseptal estable. Ateromatosis aortocoronaria. Hernia abdominal sin signos de complicación. Resto del estudio sin cambios.